Antecedentes: Neoplasia renal.
Hallazgos: Se han hecho evidentes numerosos nódulos pulmonares bilaterales compatibles con metástasis, de hasta 12 mm. También persiste la lesión endobronquial descrita en el lóbulo inferior derecho, actualmente de mayor de tamaño, mide 15 mm de grosor y medía 10 mm en esta misma orientación. Bandas atelectásicas en el lóbulo inferior derecho. Leve derrame pleural derecho, marginal. Persiste la lesión nodular de 12 mm en el eje menor adyacente a cuerpo vertebral superior izquierdo. Corazón y grandes vasos sin variaciones. Aumento de calibre y arteria pulmonar, mide 32 mm Adenopatía hiliar derecha de 14 mm en el eje menor. También se observan adenopatías adyacente a la arteria pulmonar de 10 mm que no estaba presente previamente. Signos de hiperparatiroidismo secundario.
Impresión: Aumento de tamaño de la lesión endobronquial derecha. Aparición de numerosos nódulos pulmonares bilaterales compatibles con metástasis. Adenopatía hiliar derecha y mediastínica izquierda.